Informe de TC de tórax
Descripción de hallazgos: Árbol tráqueo-bronquial principal permeable. Grandes vasos mediastínicos de trayecto y calibre normal. El tronco de la arteria pulmonar mide 28 mm, la aorta ascendente 33 mm y la descendente 25 mm. Pulmones bien insuflados, sin imágenes de condensación. Nódulo de 3 mm en el LSD y otros no mayores de 2 mm. No se observa derrame pleural ni pericardico. Se observan varios linfonodos mediastínicos menores a 10 mm de tamaño. Corazón de tamaño normal. Leve engrosamiento pericárdico. Calcificaciones parietales del arco aortico y coronaria izquierda. Esqueleto óseo sin alteraciones.
Impresión: Pequeño nódulo en el LSD de naturaleza indeterminada. Ateromatosis aortica y coronaria.